TC DE TÓRAX
DESCRIPCIÓN DE HALLAZGOS: Árbol traqueobronquial principal permeable. Secreción en tráquea distal. La masa pulmonar derecha que se controla, muestra estabilidad en su tamaño (mide 15 x 36 mm) y morfología respecto a estudio previo (antes15 x 35). Atelectasia del lóbulo medio sin variación. No se observan focos de condensación ni han aparecido nuevos nódulos pulmonares. Enfisema pulmonar centrolobulillar moderado y paraseptal leve, estable. Superficie pleural sin alteraciones. Grandes vasos mediastínicos permeables. Aorta y tronco arteria pulmonar de calibre normal. Placas ateromatosas hipodensas en aorta torácica. Vena yugular interna izquierda de menor calibre, sin variación. Corazón de tamaño normal, sin derrame pericárdico. No han aparecido linfonodos mediastínicos o hiliares mayores a 10 mm. Esqueleto torácico sin lesiones de aspecto agresivo evidentes.
IMPRESIÓN DIAGNÓSTICA: Masa pulmonar derecha sin variaciones en tamaño y morfología. El resto del estudio no presenta cambios.